TOMOGRAFÍA COMPUTADA DE TÓRAX

HALLAZGOS:
Adecuado contraste de la arteria pulmonar y sus ramas, no se observaron trombos. Tronco arterial pulmonar de calibre normal. Corazón de tamaño normal, no se observa derrame pericárdico. Aorta torácica permeable y de calibre normal. No se observaron adenopatías ni derrame pleural. Vía aérea principal permeable. Algunos nódulos pulmonares bilaterales, de distintos tamaños, sólidos, de distribución al azar, el mayor bilobulado de 10 mm en el lóbulo superior izquierdo. Sin lesiones óseas de carácter agresivo.

IMPRESIÓN:
Sin evidencias de tromboembolismo pulmonar. Nódulos pulmonares bilaterales, que pudieran corresponder a implantes secundarios.